HALLAZGOS:
Se obtiene contraste adecuado de la arteria pulmonar. No se observa imágenes sugerentes de trombo. Tronco de la arteria pulmonar de calibre normal. Discreto aumento de tamaño de lãs câmaras cardíacas. Relacion VD/VI igual a 1. Árbol tráqueo-bronquial principal permeable. Placas calcificadas en las paredes aorticas. Pulmones bien insuflados, sin sombras de condensación ni nódulos. Pequeñas densidades centrolobulillares en arbol en brote en el segmento posterior de ambos lobulos superiores. No se observa derrame pleural. No se observa linfonodos mediastínicos aumentados de tamaño.

IMPRESIÓN:
Examen negativo para TEP. Las densidades centrolobulillares de los lobulos superiores pueden corresponder a bronquiolitis infecciosa.